TC de tórax

Hallazgos:
Examen técnicamente adecuado, con buena opacificación de la arteria pulmonar y sus ramas. No se observan defectos de llene en el árbol arterial pulmonar compatibles con trombos. Tronco de la arteria pulmonar de 25 mm de diámetro. Cámaras cardiacas de tamaño conservado, con relación VD/VI < 1. Grandes vasos mediastínicos sin alteraciones. No se observan linfonodos mediastínicos aumentados de tamaño. Moderado neumomediastino, posiblemente en contexto postquirúrgico. Derrame pleural bilateral, de leve cuantía a derecha y moderada a izquierda. Pericardio sin alteraciones. Árbol traqueo-bronquial principal permeable. Atelectasia pasiva completa de los segmentos basales y parcial del segmento superior del lóbulo inferior izquierdo. No se identifican imágenes de condensación ni nódulos. Esqueleto torácico sin lesiones traumáticas ni infiltrativas evidentes. Cambios postquirúrgicos cervicales anteriores, con clips quirúrgicos en piel, dos tubos de drenaje uno en el mediastino anterior y el otro retro clavicular izquierdo. Enfisema subcutáneo cervical y en ambas regiones axilares.

Impresión:
Examen sin evidencias de tromboembolismo pulmonar. Derrame pleural bilateral, mayor a izquierda, asociada a atelectasia del lóbulo inferior izquierdo casi su totalidad. Cambios post quirúrgicos cervicales anteriores, asociados a moderado neumomediastino y enfisema subcutáneo cervical y en ambas regiones axilares.